Descripción de hallazgos: Árbol traqueobronquial principal permeable, con algunas secreciones traqueales. Se han resuelto casi en su totalidad dos focos de vidrio esmerilado en el pulmón izquierdo visible en estudio previo, persisten discretos vidrio esmerilado en el lóbulo inferior del mismo lado. Han aparecido focos de esmerilado periférico en los segmentos basales posterior y lateral del lóbulo inferior derecho, lo que se encontraban atelectasiados en el estudio previo, persistiendo atelectasia parcial del segmento basal posterior del mismo lóbulo. Ha aparecido leve neumotórax derecho, asociado a una opacidad periférica en el segmento apical del lóbulo superior, de aspecto atelectásico. Moderado derrame pleural derecho, de menor cuantía que en estudio previo. Corazón de tamaño normal. Contenido aéreo sacular en el mediastino superior, sin cambio respecto a estudio previo. Dilatación de la vena mamaria interna derecha, sin cambios. No se observan linfonodos mediastínicos ni hiliares aumentadas de tamaño. No se identifican lesiones de carácter agresivo en el esqueleto torácico. Leve espondilosis dorsal. Gran hernia hiatal, con ascenso del fondo y parte del cuerpo gástrico hacia el tórax, sin cambios significativos.
Impresión: Neumotórax derecho leve, de reciente aparición. Moderado derrame pleural derecho, de menor cuantía. Disminución de los focos de vidrio esmerilado a izquierda y aparición de focos similares basales derechos, de aspecto inflamatorio. Resto del estudio sin cambios.